DESCRIPCIÓN DE HALLAZGOS:
Nódulo no mayor de 2 mm de diámetro paracisural a nivel del lóbulo medio, sin cambios. Nódulo de 3 mm en el segmento superior del lóbulo inferior izquierdo, sin cambios. Finos tractos lineales de aspecto residual asociado a algunas bronquiectasias por tracción en el lóbulo medio, también sin cambios. No han aparecido otras lesiones nodulares. El árbol traqueo bronquial principal se observa permeable. Las estructuras vasculares mediastínicas no presentan alteraciones salvo una pequeña placa calcificada en la aorta descendente. No observo linfonodos mediastínicos aumentados de tamaño. En el cuerpo vertebral C7 ha aparecido una zona esclerótica irregular que se sugiere evaluar dirigidamente.

IMPRESIÓN:
Pequeños nódulos pulmonares benignos estables en tamaño en cuatro años de seguimiento. Zona esclerótica en cuerpo vertebral C7 que se sugiere evaluar dirigidamente.